TC de tórax
Hallazgos: Se obtuvo adecuada representación del tronco y de las ramas de la arteria pulmonar, demostrando permeabilidad hasta el nivel subsegmentario, no se observa imágenes endoluminales sugerentes de trombo, no hay ramas disminuidas de calibre ni ocluidas. La aorta torácica presenta moderada ateromatosis a nivel del arco y la porción descendente, las arterias bronquiales son finas. El corazón presenta un aumento relativo de tamaño del ventrículo derecho, con una relación de diámetro VD - VI mayor a uno, hay reflujo del medio de contraste hacia la vena cava inferior. No observo derrame pleural ni pericárdico. No observo adenopatías mediastínicas. En el parénquima pulmonar se confirma una extensa enfermedad intersticial con importante fibrosis asociada. A nivel del septo interauricular se observa una imagen compatible con foramen oval permeable y flujo de medio de contraste de derecha a izquierda.
Impresión: Sin evidencias de tromboembolismo pulmonar actual. Signos de sobrecarga del ventrículo derecho. Enfermedad pulmonar difusa, con importante fibrosis asociada.